TC DE TÓRAX

DESCRIPCIÓN DE HALLAZGOS:
Árbol tráqueo-bronquial principal permeable. Grandes vasos mediastínicos de trayecto y calibre normal. Pulmones bien insuflados, no se observan focos de condensación. Segmento Medida (mm) Posterior del LSD 5 Cisura menor 3 nódulos 4 Apicoposterior LSI 4 No se observa derrame pleural ni neumotórax. Linfonodos mediastínicos de características habituales. Corazón de tamaño normal.

IMPRESIÓN:
Nódulos pulmonares sin cambios.